Informe de TC de tórax
Hallazgos: Examen técnicamente adecuado, con buena opacificación de la arteria pulmonar y sus ramas. No se observan defectos de llene en el árbol arterial pulmonar compatibles con trombos. El tronco de la arteria pulmonar de diámetro normal, mide 26 mm. Cámaras cardiacas de tamaño conservado, con relación VD/VI < 1. Grandes vasos mediastínicos permeables, de trayecto y calibre normal. Placas calcificadas en la aorta y vasos supraaórticos. No se observa linfonodos mediastínicos mayores a 10 mm en su eje menor. Superficies pleurales y pericardio sin alteraciones. Árbol traqueo-bronquial principal permeable. Tubo endotraqueal con extremo distal a 21 mm de la carina. Compromiso pulmonar parcialmente comparable dado la adquisición en prono actual. Aumento en la extensión y densidad de las condensaciones con componente atelectásico de los segmentos anteriores de lóbulos superiores e inferiores, LM y língula. Los segmentos antideclives presentan mejor insuflación, con disminución de las opacidades parcheadas en vidrio esmerilado y pequeños focos de condensación. Sonda enteral con extremo distal en antro gástrico. Se ha retirado el catéter yugular derecho. Se ha instalado un catéter venoso central periférico derecho con extremo distal en la vena subclavia. Esqueleto torácico sin lesiones de aspecto agresivo. Leve acuñamiento anterior del cuerpo vertebral de T11 y T12, sin cambios.
Impresión: Examen sin evidencia de tromboembolismo pulmonar. Extensa neumonía multifocal, con desarrollo de condensaciones atelectásicas en segmentos anteriores (declives), y disminución de la densidad de los focos neumónicos en segmentos posteriores. Resto del estudio sin cambios significativos.